Informe de TC de tórax
Hallazgos: Tráquea y bronquio izquierdo permeables. Secreciones en bronquio principal derecho, que determinan condensación-atelectasia parcial del lóbulo superior derecho y lóbulo medio y casi completa del lóbulo inferior derecho. Focos parcheados de relleno alveolar y vidrio esmerilado en lóbulo inferior izquierdo. Nódulo sólido de 6 mm en segmento lateral del lóbulo inferior izquierdo, sin cambios. Leve derrame pleural derecho y laminar izquierdo. Cardiomegalia, con crecimiento de cámaras derechas. No se observa derrame pericárdico. Tronco de arteria pulmonar de calibre conservado, sin embargo hay dilatación de sus ramas principales. Restantes grandes vasos mediastínicos de trayecto y calibre normal. Ateromatosis aórtica, con compromiso de vasos supraaórticos y arterias coronarias, sin cambios. Adenopatías hiliares derechas, paratraqueales y subcarinales de hasta 10 mm. Ascenso del hemidiafragma derecho. Sonda enteral acodada en esófago proximal. Extenso compromiso osteoblástico en esqueleto torácico. No se observa fracturas.
Impresión: Condensación y atelectasia parcial del lóbulo superior derecho y lóbulo medio y casi completa del lóbulo inferior derecho, con signos de obstrucción de bronquio principal por secreciones. Focos de relleno alveolar y vidrio esmerilado en lóbulo inferior izquierdo. Leve derrame pleural derecho. Nódulo pulmonar izquierdo, sin cambios. Cardiomegalia. Adenopatías mediastínicas, posiblemente reactivas. Resto sin variaciones.